TC de tórax
Descripción de hallazgos: Reservorio de quimioterapia en región pectoral izquierda, con extremo distal en vena cava superior. Árbol traqueo-bronquial principal permeable. No se observa focos de condensación Nódulo de 3 mm, en segmento apical del lóbulo superior derecho (imagen 78), sin cambios. No se observan nuevos nódulos. Superficies pleurales y pericardio sin alteraciones. Corazón de tamaño normal. Grandes vasos mediastínicos de trayecto y calibre normal. No se observan linfonodos hiliares ni mediastínicos mayores de 10 mm. Bocio leve Esqueleto torácico sin evidencia de lesiones infiltrativas ni destructivas.
Impresión diagnóstica: Pequeño nódulo pulmonar estable en tamaño. TRX TOMOGRAFIA COMPUTADA DE TORAX CON CONTRASTE